Descripción de hallazgos: Vía aérea principal permeable. Pequeño traqueocele posterior izquierdo. Opacidades reticulares pulmonares bilaterales de distribución periférica y predominio basal, asociadas a bronquiectasias y bronquiolectasias por tracción y extensa panalización en los lóbulos inferiores, mayor a derecha. Mínimo enfisema paraseptal en lóbulos superiores. Focos de relleno alveolar mal definidos en segmentos basales del lóbulo inferior derecho. Tenues opacidades en vidrio esmerilado en el lóbulo inferior izquierdo. Algunos nódulos pulmonares calcificados, benignos. No se observa derrame pleural. Grandes vasos mediastínicos de calibre conservado, con extensas calcificaciones aórticas y en troncos supraaórticos. Corazón de tamaño normal. Calcificaciones en arterias coronarias y plano valvular mitral. Linfonodos mediastínicos de hasta 9 mm en la región paratraqueal inferior derecha. Tiroides aumentada de tamaño, de parénquima heterogéneo, con áreas nodulares hipodensas y algunas calcificaciones. Hernia hiatal por deslizamiento.
Impresión diagnóstica: Hallazgos compatibles con fibrosis pulmonar, con patrón consistente con UIP. Focos de relleno alveolar en lóbulo inferior derecho. Ateromatosis cálcica aortocoronaria y de troncos supraaórticos. Bocio nodular. Hernia hiatal.